Tomografía computada de tórax

Descripción de hallazgos:
Tráquea y bronquios permeables, de calibre normal. Parénquima pulmonar de estructura conservada, sin focos de condensación. Nódulo de 6 mm en el segmento posterior del LII. Grandes vasos de trayecto y calibre conservado. Corazón de tamaño normal. Linfonodos mediastínicos normales. No se observan adenopatías axilares ni en las regiones cervicales visibles. Estructura ósea conservada.

Impresión:
Pequeño nódulo pulmonar izquierdo de naturaleza indeterminada.